INFORME DE TC DE TÓRAX
HALLAZGOS: Árbol traqueo-bronquial principal permeable, con engrosamiento de la pared bronquial. Bronquiectasias y bronquielectasias de distribución periférica, de predominio en los lóbulos inferiores, asociado a retículo con gradiente apicobasal. Párrafo escasas imágenes de panalización. No se observan focos de condensación ni nódulos sospechosos. Superficie pleural sin alteraciones. Corazón de tamaño normal. Leve derrame pericárdico. Grandes vasos mediastínicos de trayecto y calibre normales. Ateromatosis cálcica en arco aórtico y aorta descendente. No se observan linfonodos mediastínicos aumentados de tamaño. Esqueleto torácico sin lesiones traumáticas ni infiltrativas evidentes. Cambios degenerativos y espondilosis dorsal. Hernia hiatal por deslizamiento. Ascitis.
IMPRESIÓN: Estudio sin evidencias de diseminación de primario conocido. Signos de fibrosis pulmonar, con patrón de neumonía intersticial usual (UIP). Leve derrame percárdico. Hernia hiatal por deslizamiento. Ascitis.